Hallazgos:
Examen técnicamente adecuado, con buena opacificación de la arteria pulmonar y sus ramas. No se observa defectos de llene en el árbol arterial pulmonar compatibles con trombos. Tronco de la arteria pulmonar de 25 mm de diámetro. Cámaras cardiacas de tamaño conservado, con relación VD/VI < 1. Pericardio sin alteraciones. Grandes vasos mediastínicos sin alteraciones. Adenopatias hiliares bilaterales de hasta 25 mm y mediastinicas de hasta 28mm. Árbol traqueo-bronquial principal permeable. Pulmones adecuadamente insuflados. Se identifica opacidades en vidrio esmerilado de distribución difusa, bilateral, de predominio peribroncovascular y perihiliar, con respeto periférico, asociado a imágenes de manguito peribronquial y a engrosamiento septal de patrón liso bibasal y perihiliar. Mínimo derrame pleural laminar bilateral. Esqueleto torácico sin lesiones traumáticas ni infiltrativas evidentes.

Impresión diagnóstica:
Examen sin evidencias de tromboembolismo pulmonar. Los hallazgos descritos pueden corresponder como primera posibilidad a un edema pulmonar agudo, menos probable a hemorragia alveolar o a etiología inflamatorio-infecciosa. Adenopatias hiliares y mediastinicas.